TC DE TÓRAX
HALLAZGOS: Árbol tráqueo-bronquial principal permeable. Ascenso del hemidiafragma derecho. No se observa focos de condensación. Atelectasia parcial de la língula, sin cambios. Persiste nódulo pulmonar sólido de 7 mm, en el lóbulo inferior derecho (imagen 165), con calcificaciones en su interior, asociado a bandas parenquimatosas, de aspecto cicatricial, sin cambios significativos. Pequeño nódulo de 2 mm en el segmento apical del lóbulo superior derecho (imagen 62) y otro de 4 mm en el segmento superior del lóbulo inferior ipsilateral (imagen 158), ambos sin cambios. No se observa derrame pleural. Linfonodos calcificados hiliares y mediastínicos, sin cambios. No se observa adenopatías mediastínicas. El resto del estudio no presenta nuevos hallazgos relevantes que consignar.
IMPRESIÓN: Control de nódulos pulmonares derechos, sin cambios. Atelectasia cicatricial de la língula, sin cambios.